Informe de TC de tórax

Hallazgos:
Artefacto por movimiento respiratorio, mayor en las bases, que disminuye la calidad de imagen. Árbol traqueobronquial principal permeable. Engrosamiento parietal bronquial difuso e impactaciones mucosas en la vía aérea distal, especialmente en las bases. Bandas atelectásicas bibasales. Nodulillos centrolobulillares periféricos en el lóbulo medio y en el segmento basal anterior del lóbulo inferior derecho. No se observa focos de condensación ni nódulos de morfología sospechosa. Moderado enfisema centrolubulillar y paraseptal leve. Engrosamientos pleuroparenquimatosos apicales bilaterales, algo mayor a derecha. No se observa derrame pleural ni pericárdico. Corazón de tamaño normal. Calcificaciones coronarias. Grandes vasos mediastínicos de calibre normal. El tronco de la arteria pulmonar mide 24 mm. Ateromatosis cálcica aórtica y de vasos supraaórticos. No se observaron linfonodos mayores de 10 mm. No se observan lesiones óseas de aspecto agresivo. Pequeña hernia hiatal por deslizamiento. Dilatación de la vía biliar extrahepática leve, sin factor obstructivo evidente.

Impresión:
Signos de bronquiolitis infecciosa basal derecha. Enfisema pulmonar. Ateromatosis aortocoronaria. Hernia hiatal.